TC de tórax

Hallazgos:
Vía aérea principal permeable. No se observa imágenes de condensación. Múltiples nódulos y masas pulmonares sólidas bilaterales, de distintos tamaños, la mayor de aproximadamente 32 mm en el segmento medial del lóbulo medio. No se observa derrame pleural ni neumotórax. Tronco de la arteria pulmonar y aorta torácica de calibre conservado. Corazón de tamaño normal. Leve cantidad de líquido pericárdico. Numerosos linfonodos aumentados de tamaño axilares, supraclaviculares, mediastínicos prevasculares, paratraqueales superiores derechos, paracardíacos bilaterales y a nivel de la línea media, los de mayor tamaño de centro hipodenso de hasta 45 mm en la región axilar derecha. Estos últimos se asocian a aumento de densidad del tejido adiposo circundante. Una adenopatía supraclavicular a derecha comprime la vena yugular interna, la que se encuentra permeable y un nódulo sólido comprime la aurícula derecha. Múltiples nódulos sólidos subcutáneos y en los planos musculares de la pared torácica, también algunos de ellos de centro hipodenso.

Impresión:
Nódulos y masas pulmonares bilaterales y nódulos sólidos de pared torácica compatibles con implantes secundarios. Adenopatías axilares, supraclaviculares y mediastínicas bilaterales según lo descrito, con cambios de aspecto inflamatorio en el tejido circundante en la región axilar derecha.